HALLAZGOS:
Árbol traqueo-bronquial principal permeable. No se observan focos de condensación ni nódulos sospechosos. No se observa derrame pleural ni pericárdico. Corazón y grandes vasos de calibre y trayecto normal. No se observa linfonodos mediastínicos aumentados de tamaño. Esqueleto torácico sin lesiones traumáticas ni infiltrativas. En lóbulo izquierdo de tiroides se observa nódulo hipodenso de 4 mm.

IMPRESIÓN:
Examen sin evidencia de diseminación intratorácica. Pequeño nódulo tiroideo hipodenso.